Hallazgos:
No se observan defectos de llene en el árbol arterial pulmonar compatibles con trombos. Tronco de la arteria pulmonar de 23 mm de diámetro. Cámaras cardiacas de tamaño conservado, con relación VD/VI < 1. Pericardio sin alteraciones. Grandes vasos mediastínicos sin alteraciones. Linfonodos paratraqueales inferiores derechos y subcarinales aumentados de tamaño, sin cambios en comparación a examen previo. Masa espontáneamente hiperdensa en mediastino anterior que no realza con el medio de contraste de 87 x 40 mm aproximadamente. Ha aumentado discretamente de tamaño, confluyendo y perdiendo definición algunas imágenes nodulares adyacentes. Aumento de las opacidades en vidrio esmerilado mal delimitadas de predominio en lóbulo superior derecho asociado a imágenes quísticas en el segmento apical del LSD Derrame pleural bilateral leve, mayor a izquierda y atelectasias basales pasivas secundarias. Arbol traqueo-bronquial principal permeable. Fracturas de arcos anteriores de las costillas tercera a sexta izquierdas y primera a sexta derechas.

Impresión diagnóstica:
Examen sin evidencias de tromboembolismo pulmonar. Fracturas costales bilaterales. Masa mediastínica anterior cuyas características son compatibles con hematoma. Opacidades en vidrio esmerilado y quísticas pulmonares derechas que pueden estar en contexto de contusión pulmonar y focos de laceración pulmonar. Derrame pleural bilateral leve y atelectasias pasivas.